Informe de TC de tórax
Hallazgos: Engrosamiento bronquial bilateral. En ambos pulmones se observan numerosas opacidades nodulares con morfología de árbol en brote asociado a moderado engrosamiento bronquiolar y algunas opacidades de relleno alveolar peribronquial y focos de condensación en segmentos basales de ambos lóbulos inferiores, mayor en el lado izquierdo. Nódulo de 15 mm. en el segmento superior del lóbulo inferior derecho con dos calcificaciones gruesas centrales en su espesor. Grandes vasos de trayecto y calibre conservado. Arterio-esclerosis aórtica y de arterias coronarias. Corazón de tamaño normal. Pericardio sin alteraciones. Linfonodos mediastínicos e hiliar izquierdo calcificados.
Impresión: Hallazgos compatibles con focos de condensación basal bilateral y bronquiolitis infecciosa. Nódulo pulmonar derecho posiblemente benigno. Su sugiere control. Arterio-esclerosis aórtica.